INFORME DE TC DE TÓRAX

HALLAZGOS:
Examen técnicamente adecuado, con buena opacificación de la arteria pulmonar y sus ramas. No se observa defectos de llene en el árbol arterial pulmonar compatibles con trombos. Tronco de la arteria pulmonar de calibre normal, mide 23 mm de diámetro. Cámaras cardiacas derechas aumentadas de tamaño, con relación VD/VI > 1. Dilatación de la aorta ascendente, mide 43 mm. Ateromatosis parcialmente calcificada en el origen de la arteria subclavia izquierda. No se observa linfonodos mediastínicos aumentados de tamaño. No se observa derrame pleural ni pericárdico. Árbol traqueo-bronquial principal permeable. Tenues opacidades en vidrio esmerilado periféricas en los segmentos posteriores, que podrían estar en contexto de hipoinsuflación. Leve enfisema paraseptal. No se observa imágenes de condensación de nódulos de aspecto sospechoso. Pequeño nódulo de 3 mm en el segmento medial del lóbulo medio, inespecífico. Esqueleto torácico sin lesiones traumáticas ni infiltrativas.

IMPRESIÓN:
Examen sin evidencias de tromboembolismo pulmonar. Cardiomegalia leve, a expensas de las cámaras cardíacas derechas. Dilatación de la aorta ascendente. Leve enfisema pulmonar.